TOMOGRAFÍA COMPUTADA DE TÓRAX
HALLAZGOS: Árbol traqueo bronquial permeable. Tráquea y bronquios de paredes levemente engrosadas, con bronquiectasias en lóbulos inferiores, medido y língula, con fenómenos de impactación mucosa distal en la base derecha y pequeño broncocele periférico en la língula inferior. Opacidades difusas en vidrio esmerilado en los segmentos basales y superior del lóbulo inferior derecho , sin identificar focos de relleno alveolar ni engrosamiento del intersticio. En el segmento lateral del lóbulo medio (imagen 171) existe una imagen nodular, de bordes espiculados, en estrecho contacto con el bronquio segmentario, que mide aproximadamente 22 mm en su diámetro mayor. También se visualizan otros nódulos menores de 3 mm en el segmento apical superior del lóbulo superior derecho (imagen 41), para cisurales bilaterales, y un nódulo subsólido de 4 mm en el segmento apical del lóbulo superior izquierdo (imagen 34). Extenso enfisema paraseptal y centrolobulillar. Superficies pleurales y pericardio sin alteraciones. No se observa derrame pleural. Corazón de tamaño normal. Calcificaciones coronarias. Marcapaso unicameral con electrodo distal en la punta de ventrículo derecho. Tronco bovino. Extensa ateromatosis del cayado aórtico y de la aorta descendente, la cual tiene trayecto elongado y en los cortes abdominales se evidenciaba con una dilatación aneurismática y prótesis endovascular. Adenopatía de 12 mm en grupo paratraqueal inferior derecho. Esqueleto torácico evaluados sin lesiones traumáticas ni destructivas evidentes. Hernia hiatal por deslizamiento.
IMPRESIÓN: Opacidades pulmonares focales multifocales, inespecíficas. Considerar origen inflamatorio. Nódulos pulmonares bilaterales, con aspecto sospechoso del nódulo descrito en lóbulo medio y una adenopatía paratraqueal inferior derecha. Se sugiere evaluar dirigidamente. Bronquiectasias bilaterales. Extenso enfisema paraseptal y centrolobulillar. Ateromatosis aorto - Coronaria.